Tomografía computada de tórax
Descripción de hallazgos: Se obtuvo buena representación del tronco y las ramas de la arteria pulmonar. No se observan defectos de llenado sugerentes de trombo en la arteria pulmonar y sus ramas. El calibre del tronco de la arteria pulmonar alcanza 3,3 cm. La relación entre el diámetro del ventrículo derecho y el ventrículo izquierdo es mayor a 1. El grosor de la pared del ventrículo izquierdo se encuentra aumentado, medido en 17 mm a nivel del septo. No se observa derrame pericárdico. Derrame pleural bilateral de carácter moderado a severo que determinan condensaciones atelectásicas de los lóbulos inferior derecho y segmentos basales del lóbulo inferior izquierdo. El resto del parénquima pulmonar no presenta alteraciones significativas. Aorta de calibre conservado, con algunas placas de ateroma calcificadas en su pared. No se observa linfonodos mediastínicos mayores de 10 mm de diámetro. Tubo endotraqueal con su extremo distal a 25 mm de la carina. Sonda enteral con su extremo distal a nivel abdominal. Significativo reflujo de medio de contraste hacia venas suprahepáticas.
Impresión diagnóstica: Examen negativo para TEP. Signos de hipertensión pulmonar. Hipertrofia ventricular izquierda. Derrame pleural bilateral asociado a atelectasia de lóbulos inferiores. Ateromatosis cálcica de la aorta.